Tomografía computada de tórax

Hallazgos:
Examen técnicamente adecuado, con adecuada opacificación de la arteria pulmonar y sus ramas principales. No se observan defectos de llene categóricos en el árbol arterial pulmonar compatibles con trombos. Tronco de la arteria pulmonar de 27 mm de diámetro. Cámaras cardiacas de tamaño conservado, con relación VD/VI < 1. Grandes vasos mediastínicos sin alteraciones. Algunos linfonodos mediastínicos menores de 10 mm. Superficie pericárdica sin alteraciones. No se observa derrame pleural. Tráquea y bronquios principales permeables. No ha variado significativamente el patrón de atenuación en mosaico y moderado vidrio esmerilado difuso bilateral de distribución parcheada perihiliar y predominio en pulmón derecho, con mínimo engrosamiento septal. Tampoco muestra variación significativa del retículo periférico de predominio en bases y en campo pulmonar derecho asociado bronquiectasias y bronquiolectasias por tracción. Panalización en lóbulo medio, sin cambios. No han aparecido nuevas imágenes de condensación pulmonar. Ascenso diafragmático derecho, sin cambios significativos. Resto sin variaciones.

Impresión:
Examen sin evidencias de tromboembolismo pulmonar. Resto sin variaciones significativas.